Informe de TC de tórax

Hallazgos:
Árbol traqueo-bronquial principal permeable. Pulmones adecuadamente insuflados. Nódulos calcificados bilaterales y nódulos subpleurales de hasta 8 mm, de aspecto benigno. Opacidades bi basales posteriores en vidrio esmerilado. Engrosamiento peribronquial bilateral basal. Superficies pleurales y pericardio sin alteraciones. Corazón de tamaño aumentado. Grandes vasos mediastínicos de trayecto y calibre normales. Ateromatosis aórtica. Calcificaciones en la raíz aórtica. No se observan linfonodos mediastínicos aumentados de tamaño. Esqueleto torácico sin lesiones. Incidentalmente se observan signos de daño hepático crónico asociado a esplenomegalia y algunos shunt.

Impresión:
Cardiomegalia. Las opacidades en vidrio esmerilado y el engrosamiento peribronquial pueden estar en el contexto de congestión pulmonar de causa cardiaca. Ateromatosis aórtica. Signos de daño hepático crónico asociado a hipertensión portal.